INFORME DE TC DE TÓRAX
ANTECEDENTES CLÍNICOS: Sospecha de tromboembolismo pulmonar, disnea de inicio súbito. Se cuenta con examen de agosto de 2017.
HALLAZGOS: Adecuado contraste de la arteria pulmonar y sus ramas principales. No se observa defectos de llene sugerentes de trombos. Tronco arterial pulmonar de calibre normal. Corazón de tamaño conservado. No se observa derrame pericárdico. Aorta torácica de calibre normal, permeable. No se observa adenopatías mediastínicas. No se identifica derrame pleural. Vía aérea principal permeable. No se observa focos de condensación. Algunas opacidades nodulares en vidrio esmerilado en el segmento posterior del lóbulo superior derecho y lóbulo inferior izquierdo de hasta 9 mm, sin cambios. Esqueleto torácico sin lesiones traumáticas, destructivas. Nódulo suprarrenal izquierdo de 23 mm bien delimitado, con densidad de -17 UH.
IMPRESIÓN: Sin evidencias de tromboembolismo pulmonar. Pequeños focos de vidrio esmerilado en lóbulos superior derecho e inferior izquierdo persistentes. Adenoma suprarrenal izquierdo.